Tomografía computada de tórax
Hallazgos: Árbol tráqueo-bronquial principal permeable. Pulmones bien insuflados, sin imágenes de condensación ni nódulos. No se observa derrame pleural. No se observa linfonodos mediastínicos aumentados de tamaño. Corazón de tamaño normal. No se observa derrame pericárdico. Grandes vasos mediastínicos permeables, de trayecto y calibre normal. En comparación con estudios previos se que persiste el compromiso óseo difuso, caracterizado por lesiones líticas, lo que es mas evidente que en estudio previo. Reservorio de quimioterapia en la pared torácica izquierda, con catéter venoso que se insinúa en la vena cava superior.
Impresión diagnóstica: Compromiso óseo difuso con aspecto de implantes secundarios, mas evidente que en estudio previo. No se demostró nódulos pulmonares ni adenopatías.